ANTECEDENTES CLINICOS: HALLAZGOS: Árbol tráqueo-bronquial principal permeable. Grandes vasos mediastínicos de trayecto y calibre normal. Opacidad focal de 9 mm de diámetro en el segmento apicoposterior del LSI, con imágenes de broncograma aéreo en su interior, la cual se encuentra sin cambios en relación a imágenes previas No se observa derrame pleural. No se observa linfonodos mediastínicos aumentados de tamaño. Corazón de tamaño normal.

IMPRESIÓN DIAGNÓSTICA:
Nódulo pulmonar en lóbulo superior izquierdo, sin cambios en relación a control previo